TOMOGRAFÍA COMPUTADA DE TÓRAX
HALLAZGOS: Los nódulos y opacidades nodulares bilaterales no presentan cambios al comparar con estudio previo. No se han agregado otros nódulos. No se observan focos de condensación. Superficies pleurales normales. Corazón y grandes vasos sin cambios. Signos de trombosis venosa crónica del tronco braquio-cefálico izquierdo en relación al trayecto del catéter de quimioterapia con circulación colateral asociada. No se observan adenopatías hiliares o mediastínicas. Tiroides aumentada de tamaño y con nódulos en su espesor, sin variaciones. No se observan lesiones óseas destructivas.
IMPRESIÓN: Pequeños nódulos y opacidades nodulares pulmonares sin cambios al comparar con estudio previo.